Hallazgos:
Todos los nódulos pulmonares visualizados permanecen estables en morfología y tamaño. No se han agregado otros nódulos. El nódulo de mayor tamaño se ubica en el lóbulo medio mide 9 mm. No se observan focos de consolidación pulmonar. Cambios post quirúrgicos en el hemitórax y el pulmón derecho. Grandes vasos de configuración normal. Corazón de tamaño normal. Linfonodos mediastínicos normales.

Impresión diagnóstica:
Nódulos pulmonares bilaterales, estables, sin cambios al comparar con estudio anterior.